Informe de TC de tórax
Descripción de hallazgos: Vía aérea central permeable. Moderado enfisema pulmonar centroacinar y leve enfisema paraseptal. Vidrio esmerilado difuso de ambos campos pulmonares asociado a tenues opacidades centrolobulillares también en vidrio esmerilado, de predominio en lóbulos superiores. Nódulo en vidrio esmerilado de 4 mm en el segmento apicoposterior de LSI (imagen 100). Nódulos sólidos de hasta 3 mm en el segmento lateral del LM (imagen 173), en el segmento ápico posterior del LSI (imagen 60) y segmento superior del LID (imagen 170). Bandas atelectásicas en LII y segmento medial del lóbulo medio. No se observa derrame pleural ni pericárdico. Corazón de tamaño normal. Grandes vasos mediastínicos de trayecto y calibre normales. No se observa adenopatías ni lesiones óseas infiltrativas. Pequeño nódulo hipodenso tiroideo izquierdo.
Impresión diagnóstica: Moderado enfisema pulmonar y signos de bronquiolitis respiratoria, asociados al hábito tabáquico. Pequeños nódulos pulmonares bilaterales, inespecíficos.